Tomografía computada de tórax

Descripción de hallazgos:
Árbol traqueo-bronquial principal permeable. No se observa imágenes de condensación. Los pequeños nódulos pulmonares bilaterales de distribución aleatoria descritos en examen previo no presentan cambios significativos en número ni tamaño. Superficies pleurales y pericardio sin alteraciones. Corazón de tamaño normal. Grandes vasos mediastínicos de trayecto y calibre normales. No se observa linfonodos mediastínicos comentados de tamaño. Esqueleto torácico sin lesiones destructivas ni infiltrativas evidentes. Reservorio de quimioterapia en la región pectoral derecha con extremo distal en aurícula derecha.

Impresión:
Nódulos pulmonares bilaterales de naturaleza indeterminada, sin cambios.